Tomografía computada de tórax
Hallazgos: Se logra adecuado contraste a nivel de arteria pulmonar y ramas segmentarias. No se observan defectos de llene sugerentes de trombos. Arteria pulmonar a nivel de la bifurcación de calibre normal, mide 22 mm. Cámaras cardiacas de tamaño normal, no se observa desviación septal, relación VD/VI menor a 1. Árbol tráqueo-bronquial principal permeable. Pulmones bien insuflados, no se observan focos de condensación. Se observan numerosos nódulos pulmonares y subpleurales a nivel de ambos campos pulmonares, el mayor de ellos mide 21 mm de eje mayor y se encuentra ubicado en el segmento basal anteromedial del lóbulo inferior izquierdo. Pequeños engrosamientos pleurales nodulares en el tercio superior del hemitorax izquierdo. No se observa linfonodos mediastínicos aumentados de tamaño.
Impresión: Examen negativo para tromboembolismo pulmonar. Múltiples nódulos pulmonares, probablemente corresponden a implantes secundarios.